Informe de TC de tórax
Hallazgos: Árbol traqueo-bronquial principal permeable. Pulmones poco insuflados. No se observa imágenes de condensación. No se observan nódulos. Bandas atelectásicas basales izquierdas, derechas y en LM. No se observa derrame pleural ni pericárdico. Corazón de tamaño normal. Grandes vasos mediastínicos de calibre y trayecto normales. Calcificaciones subclavias izquierdas y aórticas. No se observan linfonodos mediastínicos aumentados de tamaño. Esqueleto torácico sin lesiones óseas traumáticas ni destructivas. Imagen hipodensa en lóbulo tiroideo derecho de 12 mm. Calcificaciones mamarias bilaterales.
Impresión: Atelectasias bibasales. Nódulo tiroideo derecho.